Descripción de hallazgos:
Árbol tráqueo-bronquial principal permeable. Grandes vasos mediastínicos de trayecto y calibre normal. No se observan focos de condensación. Leve enfisema paraseptal, asociado a tenues imágenes periféricas en vidrio esmerilado, de aspecto inespecifico. Nódulo sólido de 7mm, en el segmento anterior del LSD, de naturaleza indeterminada. Nódulo sólido de 2mm, en el segmento lateral del LMD, de naturaleza indeterminada. No se observa derrame pleural. No se observa linfonodos mediastínicos aumentados de tamaño. Corazón de tamaño normal. No se observa derrame pericárdico.

Impresión diagnóstica:
Nódulo sólido en el segmento anterior de LSD, de naturaleza indeterminada. Nódulo sólido en el segmento lateral del LMD, de naturaleza indeterminada. Enfisema pulmonar leve.